Hallazgos: Árbol traqueo-bronquial principal permeable. Sin imágenes de condensación. Leve enfisema centrolobulillar de predominio en lóbulo medio e inferior derecho. Bandas subsegmentarias bibasales y cambio de aspecto cicatricial apical derecho. Múltiples nódulos pulmonares bilaterales. Nódulo calcificado de 2 mm en segmento medial lóbulo medio, resto de lesiones sin cambios significativos respecto a examen previo del 2015. Superficies pleurales y pericardio sin alteraciones. Corazón de tamaño normal Grandes vasos mediastínicos de trayecto y calibre normales No se observan linfonodos mediastínicos aumentados de tamaño Lesiones óseas escleróticas en columna vertebral sin cambios.
Impresión: Múltiples nódulos pulmonares bilaterales estables respecto a examen de 2015. Enfisema centrolobulillar sin cambios.